TC de tórax
Hallazgos: Árbol traqueo-bronquial principal permeable. Pulmones adecuadamente insuflados, sin imágenes de condensación ni nódulos. Superficies pleurales y pericardio sin alteraciones. Corazón de tamaño normal. Grandes vasos mediastínicos de trayecto y calibre normales. Reservorio de quimioterapia en región pectoral izquierda, con catéter subclavio izquierdo con su extremo en vena cava superior Linfonodos mediastínicos de tamaño normal. Esqueleto torácico sin alteraciones significativas.
Impresión diagnóstica: Examen sin evidencias macroscópicas de diseminación neoplásica intratoracica.